Informe de TC de tórax

Hallazgos:
Examen con adecuada opacificación de la arteria pulmonar y sus ramas. No se identifican defectos de llene compatibles con trombos. Vía aérea principal permeable. Focos de condensación y vidrio esmerilado periféricos bilaterales, que comprometen todos los lóbulos pulmonares, con predominio en las regiones basales. No se observa derrame pleural ni neumotórax. Grandes vasos mediastínicos de calibre normal. El tronco de la arteria pulmonar mide 23 mm. Corazón de tamaño normal. No se observa derrame pericárdico. No se identifican adenopatías. No se aprecian lesiones óseas de carácter agresivo.

Impresión:
Sin evidencia de tromboembolismo pulmonar. Neumonía multifocal, con patrón altamente sugerente de COVID-19.